TC de tórax
Hallazgos: Árbol tráqueo-bronquial principal permeable. Traqueocele en tercio superior de la traquea. Grandes vasos mediastínicos de trayecto y calibre normal. Placas de ateroma calcificadas en arco aórtico y arterias coronarias. Nódulos de 3 mm en segmento anterior del lóbulo superior derecho y segmento apicoposterior del lóbulo superior izquierdo, sin cambios con respecto a estudios previos (desde el 05.10.2010). No se observa derrame pleural. No se observa linfonodos mediastínicos aumentados de tamaño. Corazón de tamaño normal.
Impresión: Examen sin signos de diseminación secundaria en tórax Pequeño nódulo pulmonar estable en tamaño en más de dos años de seguimiento.